DESCRIPCIÓN DE HALLAZGOS: Vía aérea principal permeable. No se observan focos de condensación ni nódulos sospechosos. Moderado enfisema pulmonar de predominio centrolobulillar. No se observa derrame pleural ni engrosamientos pleurales. Corazón de tamaño normal. Grandes vasos del mediastino de calibre normal. Ateromatosis aórtica cálcica. Linfonodos mediastínicos menores de 10 mm. Linfonodos hiliares bilaterales de hasta 12 mm a derecha. Esqueleto torácico sin alteraciones.
IMPRESIÓN DIAGNÓSTICA: Adenopatías hiliares. Enfisema pulmonar. Ateromatosis aórtica cálcica.